Descripción de hallazgos:
Vía aérea principal permeable. No se observa focos de condensación. Persisten pequeños nódulos pulmonares bilaterales, el de mayor tamaño subpleural en el segmento basal anteromedial del lóbulo inferior izquierdo, de 6 mm, sin cambios de morfología y tamaño. No han aparecido otros nódulos. Superficie pleural lisa, no se observa derrame. Grandes vasos mediastínicos permeables y de calibre conservado. No se observa derrame pericárdico. No se observa adenopatías mediastínicas ni hiliares. Esqueleto torácico sin lesiones destructivas.

Impresión diagnóstica:
Pequeños nódulos pulmonares bilaterales de naturaleza indeterminada, estables en número y tamaño.